Informe de TC de tórax
Descripción de hallazgos: Árbol traqueo bronquial principal permeable. Grandes vasos mediastínicos de trayecto y calibre normal. Ateromatosis aórtica y de arterias coronarias. Pulmones adecuadamente insuflados, sin imágenes de condensación. Nódulo sólido en el segmento superior del lóbulo inferior izquierdo que medía 7 mm en el diámetro mayor transverso y actualmente mide 8 en este mismo eje. Enfisema paraseptal y centro lobulillar de predominio en los lóbulos superiores. Banda atelectásica subsegmentaria del lóbulo superior derecho. No se observan linfonodos mediastínicos aumentados de tamaño. No se observa derrame pleural ni neumotórax. Corazón de tamaño normal. No se observa derrame pericárdico. Pequeña imagen esclerótica de 9 mm a nivel de T10, que impresiona corresponder a un islote de condensación.
Impresión: Nódulo pulmonar del lóbulo inferior izquierdo, de naturaleza indeterminada, de leve mayor tamaño que en estudio previo. Moderado enfisema paraseptal y centrolobulillar.